HALLAZGOS:
Aorta torácica permeable y de calibre normal en todos sus segmentos, con un diámetro máximo de 34 mm en aorta ascendente. Presenta leve cantidad de placas de ateroma cálcicas en arco aórtico. No se observan flaps de disección ni hematomas parietales. Medidas aproximadas de la raíz y de aorta torácica son: Anillo: 29 mm, región sinusal 35 mm, unión seno tubular 33 mm, aorta ascendente máximo 34 mm, aorta descendente 25 mm. Vasos coronarios de origen habitual, con placas calcificadas. Troncos vasculares supraaórticos permeables y de calibre conservado. Placas ateromatosas cálcicas en arteria subclavia derecha, sin estenosis significativas. Cámaras cardíacas de tamaño conservado. No se observan adenopatías mediastínicas. Algunos linfonodos calcificados hiliares izquierdos. Superficie pleural y pericardio sin derrame. Árbol traqueobronquial principal permeable. No se observan focos de condensación ni nódulos pulmonares mayores a 5 mm. Opacidades pleuroapicales derechas, con tenue calcificación, de aspecto cicatricial. Trazas de enfisema centrilobular. Esqueleto torácico sin lesiones de aspecto agresivo evidentes. Pequeña hernia hiatal por deslizamiento.

IMPRESIÓN DIAGNÓSTICA:
Estudio de aorta sin evidencia de lesión aguda. Ateromatosis aortocoronaria y de vasos supraaórticos.